Hallazgos: Vía aérea principal permeable. Atelectasias subsegmentarias de lóbulo medio con algunas áreas de fibrosis. No se observan imágenes de condensación ni nódulos mayores a 4 mm. No se observa derrame pleural. Superficies pleurales y pericárdica sin alteraciones. Grandes vasos mediastínicos de calibre y trayectos normales. El tronco de la arteria pulmonar mide 23 y la aorta ascendente mide 34 mm. No se observan linfonodos mediastínicos mayores a 10 mm. de diámetro menor. Adenopatías axilares bilaterales, la mayor de 12 mm de diámetro menor. Engrosamiento de partes blandas de pared torácica derecha, de leve menor espesor, asociado a resección de segmentos anteriores de 5ta a 10da costillas ipsilaterales.
Impresión: Cambios post quirúrgicos de pared torácica derecha. Ha disminuido el espesor de las partes blandas de la pared en borde quirúrgico. No se demostró lesiones a distancia en el tórax.